Tomografía computada de tórax

Antecedentes clínicos:
Osteosarcoma metastásico en tratamiento.

Hallazgos:
Cambios quirúrgicos de metastasectomía. Los nódulos pulmonares han aumentado de tamaño p.ej. el nódulo del segmento superior del lóbulo inferior derecho que medía 24 mm mide 32 mm, un nódulo pulmonar izquierdo del lóbulo inferior que medía 22 mm, mide 38 mm. No se observa derrame pleural. Corazón y grandes vasos sin cambios. La adenopatía mediastínica ha aumentado de tamaño, medía 41 mm y mide 59 mm. Hernia hiatal sin cambios. No se identifican lesiones óseas.

Impresión:
Aumento de tamaño de los nódulos pulmonares. Aumento de tamaño de la adenopatía mediastínica.